Informe de TC de tórax
Hallazgos: Pulmones poco insuflados. Vía aérea central principal permeable. Múltiples opacidades centrolobulillares en vidrio esmerilado y pequeños focos de relleno alveolar que comprometen principalmente ambos lóbulos superiores y segmentos superiores de ambos lóbulos inferiores. Opacidades reticulares bilaterales de predominio periférico subpleural, sin claro predominio hacia las fases. Algunas bronquiolectasias y leve dilatación bronquial en lóbulos inferiores. No se observa panalización. Corazón de tamaño conservado. Mínimo líquido pericárdico. Calcificaciones extensas en vasos coronarios. No se observa derrame pleural. Aorta torácica de calibre normal, con placas calcificadas en región sinusal, arco y aorta descendente. Troncos vasculares supraaórticos elongados y con calcificaciones parietales. Tronco de la arteria pulmonar de 29 mm. Dos pequeñas adenopatías mediastínicas paratraqueal inferior derecha y subcarinal de hasta 11 mm. Esqueleto torácico sin lesiones agresivas. Secuelas de fracturas de arcos costales y uniones costo-condrales derechas. No identifico fracturas de aspecto reciente. Vía venosa central izquierda con extremo distal en vena cava superior.
Impresión diagnóstica: Múltiples opacidades centrolobulillares y de relleno alveolar bilaterales de aspecto infeccioso-inflamatorio. Signos de enfermedad pulmonar intersticial difusa incipiente. Mínimo derrame pericárdico. Ateromatosis aortocoronaria y de vasos supraaórticos.